Hallazgos:
Árbol traqueobronquial principal permeable. Compromiso pulmonar difuso caracterizado por tenue vidrio esmerilado bilateral, de distribución en parche, con algunas opacidades reticulares y bronquiolectasias por tracción, de distribución peribroncovascular, sin gradiente ápico-basal. Estas alteraciones se acompañan de focos parcheados de menor densidad del parénquima, sugerente de atrapamiento aéreo y algunas imágenes quísticas pulmonares. No se observan fenómenos de panalización. El vidrio esmerilado bilateral es de significativa menor cuantía que en TC previa. No se observa derrame pleural. Corazón aumentado de tamaño, especialmente con aumento de volumen de la aurícula izquierda. Calcificaciones valvulares aórticas. Leve cantidad de líquido pericárdico. Tronco de la arteria pulmonar aumentado de calibre, mide 31 mm. Resto de los grandes vasos mediastínicos son de trayecto y calibre normales. Ateromatosis calcificada de la aorta descendente, ramas supraaórticas y coronarias. Linfonodos cervicales inferiores, prevasculares, subaórticos, paraesofágicos y paratraqueales bilaterales superiores e inferiores aumentados de tamaño, el mayor de 15 mm. Esqueleto torácico sin lesiones destructivas. Tres imágenes focales hepáticas hopodensas, la mayor de 20 mm en segmento VI, de aspecto quístico. Hidroureteronefrosis izquierda sin factor obstructivo evidente en los segmentos visibles.

Impresión:
Enfermedad pulmonar difusa fibrótica, qu puede corresponder a neumonitis por hipersensibilidad crónica. Adenopatías mediastínicas, inespecíficas. Dilatación del tronco de la arteria pulmonar. Cardiomegalia. Ateromatosis aortocoronaria.